Tomografía computada de tórax
Hallazgos: Tráquea y bronquios principales permeables. Amputación del bronquio para los segmentos basales derechos, secundario a una masa parenquimatosa mal definida, que actualmente impresiona comprimir y producir atelectasia en los segmentos para el lóbulo medio, asociado a aumento de las focos de condensación que actualmente involucran a parte de segmentos anterior y posterior del lóbulo superior derecho. Bandas atelectásicas basales a izquierda, con algunas áreas de patrón en vidrio esmerilado que pueden ser explicados por hipoventilación. Persisten nódulos pulmonares en vidrio esmerilado del LII (imagen 90) mide 6 mm, y sólidos de 4 mm (Imagen 83) y 6 mm (Imagen 67) en el LSD, sin cambios respecto a estudio previo. No se observan nuevos nódulos pulmonares. Derrame pleural derecho moderado-severo, de mayor cuantía que estudio anterior. Pericardio sin alteraciones. Corazón de tamaño aumentado, principalmente en aurícula izquierda, con imagen de trombo en orejula izquierda de aspecto crónico. Prótesis valvulares mitral y tricúspide. Persisten calcificaciones de la aurícula izquierda, aorta y vasos supraaórticos, con trombo hipodenso en arteria subclavia izquierda que genera estenosis significativa aproximadamente 50%. Tronco de la arteria pulmonar mide 40 mm y aorta ascendente hasta 42 mm. Adenopatía subcarinal, retrocrural y paraesofágica izquierdas, esta última mide 18 mm es, no visible en estudio anterior. No se observan otras adenopatías mediastínicas. Reservorio de quimioterapia pectoral derecho y catéter venoso con extremo distal en la vena cava superior. Suturas de esternotomía continuas bien alineadas. Esqueleto torácico sin lesiones destructivas evidentes. Adenopatías del tronco celíaco de hasta 13 mm.
Impresión diagnóstica: Amputación bronquial y masa parenquimatosa neoplásica del lóbulo inferior derecho asociado a aumento de atelectasias y focos de condensación, que pueden estar en contexto inflamatorio infeccioso sobreagregado. Derrame pleural derecho moderado - severo, de mayor cuantía que en estudio previo Nódulos pulmonares sólidos a derecha y subsólido a izquierda, sin variaciones. Adenopatías subcarinal, paraesofágica y retrocrural izquierdas, no visibles en estudio anterior. Dilatación del tronco de la arteria pulmonar en contexto de hipertensión pulmonar. Cardiomegalia y trombo de orejuela izquierda, de aspecto crónico, sin variaciones. Estenosis significativa de la arteria subclavia izquierda secundaria a ateroma. Adenopatías del tronco celíaco.